HALLAZGOS: En este control no se visualiza la placa hipodensa endoluminal previamente descrita del cayado aórtico. Leve disminución de tamaño del trombo por denso ubicado en el tercio inferior de la aorta descendente, proximal del hiato aórtico. La placa hipodensa en el tercio medio de la aorta descendente torácica, a la altura de la vena pulmonar inferior izquierda, se aprecia sin cambios. No se identifican cambios inflamatorios del tejido periaórtico, hematomas ni flap de disección. Porciones visibles de los troncos supraaórticos de trayecto y calibre conservados, sin imágenes sugerentes de trombos o estenosis. Tronco de la arteria pulmonar de 28 mm de diámetro. Repermeabilización casi completa de las ramas arteriales pulmonares segmentarias para el lóbulo inferior derecho. Cámaras cardiacas de tamaño conservado, con relación VD/VI < 1. Calificación en arteria coronaria derecha. Pericardio sin alteraciones. Árbol traqueo-bronquial principal permeable. No se identifica focos de condensación ni nódulos sospechosos. Tampoco se evidencia derrame pleural ni neumotórax. Leve enfisema pulmonar, de predominio en lóbulos superiores, sin cambios. Hipodensidad cuneiforme en el tercio medio del riñón izquierdo, compatible con infarto renal.
IMPRESIÓN: Desaparición del trombo del cayado aórtico y disminución de tamaño del trombo de la aorta descendente torácica. Infarto renal izquierdo. Resto sin cambios.